Tomografía computada de tórax
Descripción de hallazgos: El examen muestra una lesión polipoidea de la aurícula izquierda, insertada inferior a la fosa oval en el septo interauricular, con un pedículo de 16 mm. de ancho. La lesión mide 25 x 19 mm, presenta bordes lisos y densidad de partes blandas con pequeñas calcificaciones en su espesor, en la reconstrucción de cine muestra escasa movilidad, sin comprometer el plano de la válvula mitral. La lesión no compromete la desembocadura de las venas pulmonares. No se observan otra lesiones intracavitarias. Las arterias coronarias presentan origen y trayecto habituales, dominancia coronaria izquierda, y ateromatosis significativa, con múltiples placas parcialmente calcificadas que provocan estenosis severas en tercio medio de la arteria DA, y ramo intermedio. Válvulas aórtica y mitral sin alteraciones morfológicas. Vía aérea central permeable. Parénquima pulmonar poco insuflado, sin imágenes de condensación ni nódulos sospechosos. Atelectasia subsegmentaria del lóbulo medio. Vasos de mediastino de calibre y trayecto conservados, no observo calcificación de la aorta ascendente. No hay contacto directo de la tabla interna del esternón con estructuras cardíacas o vasculares mayores. En las imágenes de abdomen superior no se observa alteraciones significativas. No hay lesiones óseas destructivas. No hay derrame pleural ni derrame pericárdico.
Impresión: Lesión tumoral de aurícula izquierda con características sugerentes de mixoma. Ateromatosis coronaria con lesiones de aspecto significativas de la DA media y ramo intermedio. CAD RADS 4A